Tomografía computada de tórax
Hallazgos: Moderado hidroneumotórax derecho tabicado que se dispone hacia la región posterior y inferior con un catéter de drenaje en la región basal medial. Engrosamiento liso de las hojas pleurales. Condensación y atelectasia pulmonar adyacente. Atelectasia medial adyacente al mediastino y en la base izquierda. Nódulos subsólidos en el lóbulo superior izquierdo sin variaciones. Aorta de trayecto y calibre conservado. Arteria pulmonar de calibre normal. Corazón de tamaño normal. Linfonodos mediastínicos e hiliares derechos levemente aumentados de tamaño. Estructura ósea sin lesiones destructivas o infiltrativas. Nódulo en mama derecha de 12 mm
Impresión: Hidroneumotórax derecho moderado. Catéter de drenaje basal derecho. Atelectasias pulmonares.